Tomografía computada de tórax

Antecedentes:
Ictericia más dolor hipocondrio derecho más prurito. Observación tumor de Klatskin.

Descripción de hallazgos:
Árbol traqueo-bronquial principal permeable. Secreciones en tráquea y bronquio fuente izquierdo. No identifico imágenes de condensación. Bandas atelectásicas bibasales. No se observan nódulos pulmonares mayores de 4 mm de aspecto sospechoso. Escasos pequeños quistes de aspecto enfisematoso bilaterales, de hasta 5 mm. Grandes vasos mediastínicos de calibre y trayecto conservados. Calcificaciones parietales aórticas y en arteria subclavia izquierda. Corazón de tamaño normal. Superficies pleurales y pericardio sin alteraciones. No se observan linfonodos mediastínicos ni hiliares aumentadas de tamaño. Esqueleto torácico sin lesiones de aspecto destructivo evidentes. Nódulo mamario izquierdo de 11 mm.

Impresión diagnóstica:
Estudio torácico sin evidencia de diseminación. Leve ateromatosis aórtica y de vasos supraaórticos. Nódulo mamario izquierdo.